Antecedentes clínicos:
Control CA renal.

Hallazgos:
Tráquea y bronquios principales permeables. Estructuras vasculares mediastínicas de trayecto y calibre normales. Cámaras cardíacas de tamaño normal. Pericardio fino. No se observa linfonodos mediastínicos aumentados de tamaño. En el lóbulo medio se observa tres pequeños nódulos de 4-5 mm de diámetro, con características sugerentes de linfonodo intrapulmonar (imagen 96, 105 ,145 , 169). En el lóbulo inferior izquierdo se observa un nódulo de 5 mm de diámetro inespecífico (imagen 179 ) y 2 con características de linfonodo (imagen 107 y 193). No se observa derrame pleural. No se observan lesiones óseas.

Impresión:
Control CA renal. Nódulos pulmonares con características de linfonodo intrapulmonar y uno de naturaleza indeterminada en el lóbulo inferior izquierdo..